Informe de TC de tórax
Descripción de hallazgos: Árbol traqueo-bronquial principal permeable. Pulmones adecuadamente insuflados. No se observan focos de condensación. Persisten los nódulos bilaterales de hasta 4 mm descritos en el examen previo en los segmentos apical y posterior del LSD (imagen 48 y 59), basal lateral del LID (imágenes 94 y 102), basal posterior LID (imagen 82), anterior del LSI (imagen 46), basal posterior del LII y postero y laterobasal del LII (imágenes 90 y 86). No se observa la aparición de nuevos nódulos. No se observa derrame pleural ni pericárdico. Corazón de tamaño normal. Grandes vasos mediastínicos de trayecto y calibre normales. No se observan linfonodos mediastínicos aumentados de tamaño. Persisten las lesiones líticas en los cuerpos vertebrales, en la cuarta y quinta costilla derecha, estas últimas con masa de partes blandas de discreto menor tamaño respecto al examen previo. También se observan lesiones líticas a nivel de la escápula derecha la cual presenta mayor compromiso de partes blandas. Se identifican una lesión esclerótica de 23 mm en la diáfisis humeral proximal derecha, otras a nivel de los cuerpos dorsales y en la sexta costilla izquierda. Catéter de quimioterapia en el pectoral derecho con catéter con su extremo distal en vena cava superior.
Impresión diagnóstica: Lesiones óseas según lo descrito con aspecto de implantes secundarios. Nódulos pulmonares bilaterales de naturaleza indeterminada, sin cambios respecto al examen previo.